INFORME DE TC DE TÓRAX
HALLAZGOS: Vía aérea principal permeable. Engrosamiento de las paredes bronquiales, especialmente en los lóbulos inferiores. Nódulos pulmonares bilaterales de hasta 5 mm en el segmento superior del LID (imagen 145), lóbulo superior derecho (imágenes 61, 64 y 119), segmento medial del lóbulo medio (imagen 177), lóbulo superior izquierdo (imagen 104), y lóbulo inferior izquierdo (imagen 117), algunos de los cuales presentan disposición cisural, sin cambios significativos con respecto a estudio previo. No se observa focos de condensación. Superficies pleurales y pericardio sin alteraciones. Corazón de tamaño normal. Grandes vasos mediastínicos de calibre y trayecto conservado. Disminución de tamaño de las adenopatías mediastínicas e hiliares, ninguno linfonodos supera los 10 mm, el linfonodo subcarinal consignado como el de mayor tamaño (13 mm) actualmente mide 8 mm de diámetro menor. Algunos linfonodos presentan calcificación parcial. Esqueleto torácico sin lesiones infiltrativas.
IMPRESIÓN DIAGNÓSTICA: Nódulos pulmonares bilaterales de aspecto indeterminado, sin cambios significativos. Resolución de las adenopatías hiliares y mediastínicas.